Tomografía computada de tórax

Hallazgos:
Examen técnicamente regular, con buena opacificación de la arteria pulmonar y sus ramas, presenta artefactos de movimiento respiratorio hacia las bases. No se observan defectos de llene en el árbol arterial pulmonar compatibles con trombos. Tronco de la arteria pulmonar mide hasta 31 mm de diámetro. Cámaras cardiacas de tamaño conservado, con relación VD/VI menor 1. Calcificaciones en el plano valvular mitral. Grandes vasos mediastínicos sin alteraciones. Aorta elongada con placas calcificadas parietales. No se observan linfonodos mediastínicos mayores de 10 mm de diámetro menor. Superficies pleurales y pericardio sin alteraciones. Árbol traqueo-bronquial principal permeable. Pulmones adecuadamente insuflados, sin imágenes de condensación ni nódulos sospechosos. Múltiples cambios degenerativos de la columna torácica y de las articulaciones gleno-humerales.

Impresión:
Examen sin evidencias de tromboembolismo pulmonar. Leve mayor calibre del tronco de la arteria pulmonar, inespecífico. Calcificaciones en el plano valvular mitral. Aorta elongada con placas calcificadas parietales. Múltiples cambios degenerativos de la columna torácica y de las articulaciones gleno-humerales.